TC de tórax
Hallazgos: Vía aérea principal permeable. Moderado enfisema paraseptal y centrolobulillar de predominio en ápices pulmonares. Bullas biapicales. Opacidad en banda pleuroparenquimatosa apical derecha, de aspecto cicatricial. Extenso compromiso intersticial bilateral de predominio basal y periférico, algo mayor en campo pulmonar derecho, caracterizado retículo subpleural, asociado a bronquiectasias-bronquiolectasias por tracción y extenso panal de predominio basal. A estos cambios se opacidad en vidrio esmerilado peribroncovascular en el segmento lateral de la língula. Nódulo calcificado de 6 mm apical izquierdo. No se identifica derrame pleural ni pericárdico. Calcificación nodular pleural derecha. Corazón aumentado de tamaño. Ateromatosis calcificada coronaria. Calcificaciones en plano valvular aórtico y mitral. Tronco la arteria pulmonar aumentada de calibre, mide 38 mm. Restantes vasos mediastínicos de calibre normales. Placas marginales calcificadas aórticas y de vasos supraaórticos. Adenopatías hiliares izquierdas y subcarinales calcificadas. También se identifican algunas adenopatías cervicales inferiores. Cambios degenerativos multisegmentarios de la columna dorsal y calcificación de ligamento longitudinal anterior. En el tercio medio del riñón derecho se observa una lesión cortical nodular de 10 mm, espontáneamente densa, no caracterizable en este estudio sin contraste.
Impresión: Enfermedad pulmonar difusa con elementos de fibrosis, consistente con UIP. Opacidades en vidrio esmerilado en língula, hallazgos que pueden estar en contexto de exacerbación de patología de base o dado por sobreinfección agregado. Moderado enfisema pulmonar. Ateromatosis aortocoronaria y vasos supraaórticos. Dilatación del tronco de la arteria pulmonar. Lesión nodular renal derecha espontáneamente densa, no caracterizable en este estudio sin contraste.